TC de tórax
Hallazgos: Tráquea y bronquios fuentes permeables. Engrosamiento difuso de las paredes bronquiales, de predominio en lóbulos inferiores asociado a impactación mucosa y leve patrón en mosaico con atrapamiento aéreo. Bronquiectasias cilíndricas en lóbulo medio, língula y lóbulos inferiores. Han aumentado significativamente los nódulos centrolobulillares con disposición en árbol en brote, distribuidos de forma difusa en todos los lóbulos, con mayor compromiso de las bases pulmonares. Algunos de estos nódulos confluyen formando pequeñas condensaciones en segmento basal lateral izquierdo y segmento basal posterior derecho. Atelectasia crónica del segmento medial del lóbulo medio, sin cambios. No se observa neumotórax ni derrame pleural. No observo linfonodos mediastínicos mayores de 10 mm. Corazón de tamaño normal. Sin derrame pericárdico. Placas de ateromatosis calcificada en aorta. Grandes vasos mediastínicos de calibre y trayecto conservado. Arteria pulmonar mide 22 mm. No se observa lesiones óseas destructivas. Secuela de fractura de la 6° costilla izquierda y fractura no desplazada con signos de consolidación en evolución del quinto arco costal posterior derecho. Discopatía degenerativa dorsal.
Impresión: Bronquiectasias bilaterales y signos de bronquiolitis constrictiva. Ateromatosis aórtica. Fractura costal derecha.